Informe de TC de tórax
Hallazgos: Examen técnicamente adecuado, con buena opacificación de la arteria pulmonar y sus ramas. No se observan defectos de llene en el árbol arterial pulmonar compatibles con trombos. Tronco de la arteria pulmonar de 31 mm de diámetro. Cámaras cardiacas de tamaño conservado, con relación VD/VI < 1. Ateromatosis coronaria y stent coronario. Grandes vasos mediastínicos sin alteraciones. Foco de condensación de 68 x 65 x 60 mm, para hiliar derecha, en íntimo contacto con el origen de los bronquios para los segmentos del lóbulo superior derecho y determinando amputación del bronquio para el segmento lateral del lóbulo medio. Múltiples adenopatías mediastínicas de aspecto secundario paratraqueales derechas, izquierdas, subcarinales, prevasculares y a nivel supraclavicular, la de mayor tamaño mide 22 mm en su eje menor. Moderado derrame pleural derecho y leve izquierdo. Atelectasia del segmento anterior del lóbulo inferior derecho. Atelectasia subsegmentaria de la língula. Esqueleto torácico sin lesiones. Hígado con signos de cirrosis hepática.
Impresión diagnóstica: Examen sin hallazgos de tromboembolismo pulmonar. Foco de condensación para hiliar derecha, asociada a múltiples adenopatías de aspecto secundario ipsi y contralaterales, que impresiona de origen neoplàsico, menos posiblemente inflamatorio-infeccioso. Controlar. Derrame pleural moderado a derecha y leve a izquierda. Atelectasia del segmento basal anterior del lóbulo inferior derecho. Dilatación del tronco de la arteria pulmonar. Ateromatosis aórtica y coronaria. Cirrosis hepática.